TC de tórax
Hallazgos: Examen técnicamente adecuado, con buena opacificación de la arteria pulmonar y sus ramas. En las ramas segmentarias del lóbulo superior izquierdo se observa algunos defectos de llene con disminución de calibre vasos, dilatada, que ya estaban presentes en Angiotc de agosto de 2017. No se observan trombos de tipo agudo. En particular, la imagen hipodensa descrita en el segmento distal de la arteria pulmonar derecha no es visible en fase tardía, más bien impresiona corresponder a un artefacto por flujo enlentecido. Tronco de la arteria pulmonar de 31 mm de diámetro. Las ramas pulmonares principales están dilatadas y sufren disminución brusca de calibre hacia distal. Cámaras cardiacas con relación VD/VI > 1. Discreto derrame pericárdico. Calcificaciones del anillo mitral. Resto de grandes vasos mediastínicos permeables y de calibre conservado. Ateromatosis cálcica de la aorta torácica. Dilatación de arterias bronquiales desde la aorta descendente proximal, arteria subclavia derecha, arteria mamaria derecha y arterias frénicas, miden hasta 4 mm, se dirigen fundamentalmente hacia el lóbulo superior derecho. No se observa adenopatías mediastínicas. Linfonodos calcificados subcarinales y paratraqueales derechos. No se observa derrame pleural. Árbol traqueo-bronquial principal permeable. Persiste sin variaciones atelectasia cicatricial del LSD y LM y parcial del LSI. Densidades centrolobulillares mal definidas difusas en los lóbulos inferiores. Mosaico de perfusión pulmonar bilateral. No se observa focos de condensación ni nódulos pulmonares de carácter sospechoso. Esqueleto torácico sin lesiones traumáticas ni infiltrativas evidentes, con marcada incurvación escoliótica de la columna dorsolumbar de convexidad derecha. Hernia hiatal, con ascenso del fondo gástrico al tórax, sin signos de complicación actual.
Impresión: Signos de hipertensión pulmonar. Tromboembolismo pulmonar crónico del lóbulo superior izquierdo. Extensa atelectasia cicatricial de lóbulos superiores y lóbulo medio. Signos de enfermedad de la vía aérea pequeña. Dilatación de arterias bronquiales, según lo descrito. Hernia hiatal por deslizamiento. Ateromatosis aórtica.